Tomografía computada de tórax

Hallazgos:
Artefactos de movimiento que disminuye calidad de la imagen. Árbol tráquea y bronquios principales permeable. Leve engrosamiento bronquial. Ascenso del hemidiafragma derecho. Pequeño foco de vidrio esmerilado de ubicación para-cisural mayor derecha con distribución gravitacional en el segmento posterior del lóbulo superior derecho. Vidrio esmerilado asociado atelectasias y fino retículo en ambos lóbulos inferiores con predominio basal-posterior, sin panalización evidente. No se observa sin imágenes de condensación ni nódulos sospechosos. Superficies pleurales y pericardio sin alteraciones. Corazón de tamaño que impresiona aumentado. Calcificaciones en las paredes aorticas y vasos coronarios. Aumento de calibre de la aorta ascendente con compromiso de la raíz (43 mm) y tronco pulmonar (31 mm). Resto grandes vasos mediastínicos de trayecto y calibre normales. No se observan linfonodos mediastínicos aumentados de tamaño. Esqueleto torácico sin lesiones infiltrativas.

Impresión:
Examen sin hallazgos sugerentes de neumonía. Reticulado basal bilateral inespecífico Aumento del calibre de la aorta ascendente y arteria pulmonar. Ateromatosis cálcica de aorta y arterias coronarias.